Descripción de hallazgos:
Artefacto de movimiento respiratorio, que degrada la calidad de la imagen. Vía aérea principal permeable. No se observa focos de condensación ni nódulos pulmonares mayores de 3 mm. Imagen quística aislada de 11 mm en segmento basal anterior del lóbulo inferior derecho. No se observa derrame pleural. Grandes vasos mediastínicos de calibre y trayecto conservados. Algunas calcificaciones parietales aórticas. Linfonodos mediastínicos de tamaño normal. Pequeña hernia hiatal por deslizamiento y hernias diafragmáticas posteriores con contenido adiposo. Imágenes escleróticas de aspecto no agresivo en el 6to arco costal izquierdo y vértebras, D3, D5 y D11, sin cambios.

Impresión:
Examen sin hallazgos de significado patológico.